TOMOGRAFÍA COMPUTADA DE TÓRAX
HALLAZGOS: Árbol traqueo-bronquial principal permeable, con engrosamiento difuso de las paredes bronquiales. Algunas bronquiectasias basales posteriores bilaterales. Pulmones sin imágenes de condensación. Opacidades nodulares mal definidas en vidrio esmerilado periféricas, de predominio en los lóbulos superiores. Atelectasias subsegmentarias en segmentos basales posteriores bilaterales. Algunos pequeños nódulos pulmonares cisurales, que puede corresponder a pequeño linfonodos. Leve enfisema centrolobulillar. Superficies pleurales y pericardio sin alteraciones. Corazón de tamaño normal. Grandes vasos mediastínicos de trayecto y calibre normales. Ateromatosis aórtica y coronaria. No se observan linfonodos mediastínicos aumentados de tamaño. Linfonodos hiliares pulmonares bilaterales de hasta 6 mm, inespecíficos. Múltiples lesiones líticas y escleróticas en el esqueleto óseo torácico, identificando menor altura de algunos cuerpos vertebrales dorsales medios y bajos, y fracturas patológicas dorsales y del manubrio esternal.
IMPRESIÓN: Opacidades nodulares en vidrio esmerilado bilaterales en lóbulos superiores, que pueden tener un origen inflamatorio-infeccioso. Atelectasias de segmentos basales posteriores bilaterales. Leve enfisema pulmonar. Ateromatosis aortocoronaria. Múltiples lesiones óseas de esqueleto torácico, posiblemente de origen secundario.